Tomografía computada de tórax

Descripción de hallazgos:
Árbol traqueo-bronquial principal permeable. No se observa imágenes de condensación ni nódulos pulmonares sospechosos. Superficies pleurales y pericardio sin alteraciones. Corazón de tamaño normal. Grandes vasos mediastínicos de calibre conservado. No se observan adenopatías mediastínicas, hiliares ni axilares. En particular, han desaparecido las adenopatías esofágicas inferiores vistas en estudio previo. Bocio multinodular con extensión intra torácica dependiente de la porción caudal del lóbulo tiroideo derecho, sin cambios. Reservorio de quimioterapia ubicado en el tejido subcutáneo de la región pectoral derecha con extremo distal en vena cava superior. Esqueleto torácico sin lesiones traumáticas ni infiltrativas evidentes. Espondilosis dorsal.

Impresión diagnóstica:
Examen sin evidencias de diseminación torácica. Bocio multinodular endotorácico.